Informe de TC de tórax
Hallazgos: Examen técnicamente adecuado, con buena opacificación de la arteria pulmonar y sus ramas. Se identifica tromboembolismo pulmonar masivo, con compromiso de ambas arterias pulmonares principales, y multisegmentario a nivel de los lóbulos superior medio e inferior a derecha y, superior e inferior a izquierda. Tronco de la arteria pulmonar de 28 mm de diámetro. Cámaras cardiacas una relación invertida con el volumen ventricular mayor a derecha y discreta desviación del tabique con convexidad izquierda ( VD/VI mayor a 1). Grandes vasos mediastínicos sin alteraciones. Adenoapatías mediastínicas paraaórticas que miden hasta 17 mm de diámetro mayor. Superficies pleurales y pericardio sin alteraciones. Árbol traqueo-bronquial principal permeable. Opacidades en vidrio esmerilado en el segmento ápicoposterior del LSI, en el segmento superior del LII y en el segmento lingular, que pudieran corresponder a infartos, Esqueleto torácico sin lesiones.
Impresión diagnóstica: Tromboembolismo pulmonar masivo, de curso reciente, con signos de sobrecarga ventricular derecha e imágenes de probables infartos en el pulmón izquierdo. Adenopatías mediastínicas de aspecto indeterminado.